INFORME DE TC DE TÓRAX
HALLAZGOS: Se logra adecuado contraste a nivel de arteria pulmonar y sus ramas segmentarias. En la rama segmentaria anterior del lóbulo superior derecho y rama para los segmentos basales posterior y lateral derechos, se identifica un defecto de llenado sugerente de trombo. Arteria pulmonar de calibre normal, mide hasta 23mm de diámetro máximo. La relación ventrículo derecho - ventrículo izquierdo es menor a 1 y no se observa desviación del tabique interventricular hacia la izquierda. Aorta torácica, troncos arteriales supra aorticos y arteria pulmonar de calibre normales y permeables. Corazón de tamaño normal, sin derrame pericardico. Árbol tráqueo-bronquial principal de calibre normal y permeable. Pulmones bien insuflados, sin condensación ni nódulos. Signos de enfisema paraseptal en ambos lóbulos superiores. No hay derrame pleural ni neumotórax. No se observa linfonodos mediastínicos mayores a 10 mm. Densidad hepática disminuida.
IMPRESIÓN DIAGNÓSTICA: Signos de tromboembolismo pulmonar segmentario derecho, sin signos de sobrecarga ventricular. Enfisema paraseptal bilateral. Esteatosis hepática.